INFORME DE TC DE TÓRAX
ANTECEDENTES CLÍNICOS: Asma bronquial. EPOC. TBC antigua tratada.
HALLAZGOS: Secuelas de TBC, que determinan una atelectasia cicatricial casi completa del lóbulo superior derecho con bronquiectasias y una cavidad residual, esta última de 5 x 3 cm, Hiperinsuflación compensatoria del resto de los lóbulos, granulomas calcificados y bandas cicatriciales en las regiones medias y superiores. Significativa disminución de la densidad del parénquima bilateral asociado a disminución de la vascularización, más acentuado en el lóbulo superior izquierdo y segmentos superiores de lóbulos inferiores. No se observa derrame pleural. Aorta torácica de calibre conservado. Tronco de la arteria pulmonar de calibre normal. Corazón de tamaño normal. Linfonodos hiliares o mediastínicos de tamaño normal.. Estructura ósea sin lesiones.
IMPRESIÓN: Secuelas de TBC bilateral con atelectasia casi completa y cavidad residual en el LSD. Signos de bronquiolitis constrictiva.